INFORME DE TC DE TÓRAX
DESCRIPCIÓN DE HALLAZGOS: Tráquea y bronquios principales permeables. Vasos mediastínicos de trayecto y calibre normal. Escasas placas de ateroma aórticas parcialmente calcificadas. No se observa condensación ni nódulos de aspecto sospechoso. No se observa derrame pleural. Superficie pleural lisa. Linfonodo cervical inferior izquierdo, prevasculares derechos, paratraqueales superiores e inferiores derechos, retrocrurales bilaterales e hiliares derechas aumentados de tamaño hasta 18 mm, todos de mayor tamaño que en examen previo, a modo de ejemplo, un linfonodo retrocrural derecho que medía 5 mm mide 9 mm y la adenopatía hiliar derecha de 13 mm medía 9 mm. Corazón de tamaño normal. No se observa derrame pericárdico. Esqueleto torácico sin lesiones traumáticas ni destructivas categóricas. Reservorio de quimioterapia en hemitórax derecho, con extremo distal de catéter en vena cava superior. Pequeños nódulos tiroideos izquierdos.
IMPRESIÓN: Adenopatías cervical inferior izquierda, mediastínicas bilaterales e hiliares derechas, de significativo mayor tamaño que en examen previo. Ateromatosis aórtica.